TOMOGRAFÍA COMPUTADA DE TÓRAX
DESCRIPCIÓN DE HALLAZGOS: Árbol tráqueo-bronquial principal permeable. Grandes vasos mediastínicos de trayecto normal. Tronco de arteria pulmonar de calibre aumentado (33 mm). Ateromatosis calcica ahora y coronaria. Pulmones bien insuflados, sin imágenes de condensación. Patrón reticular caracterizado por bronquiectasias por tracción, con múltiples áreas de panal de abeja de predominio periférico y basal. No se observa derrame pleural. Nódulo de 7 mm en segmento basal posterior del LID. No se observa linfonodos mediastínicos aumentados de tamaño. Corazón aumentado de tamaño, con predominancia de cavidades derechas. Hipertrofia de las paredes del tracto de salida del VD.
IMPRESIÓN: Enfermedad pulmonar intersticial difusa con características de UIP. Nódulo de naturaleza indeterminada. Signos de hipertensión pulmonar con signos de sobrecarga de cavidades derechas Ateromatosis calcica y coronaria.